HALLAZGOS: Árbol traqueo bronquial principal permeable. Pulmones sin imágenes de condensación. Nódulos pulmonares bilaterales redondeado, de contornos bien delimitados y homogéneos, sin calcificaciones, el de mayor tamaño mide 6mm de diámetro, ubicado en segmento basal posterior de lóbulo inferior izquierdo (imagen 232), que previamente medía 4 mm. Superficies pleurales normales Grandes vasos mediastinicos de trayecto normal. Aorta y tronco de arteria pulmonar son de diámetro normal. Silueta cardiaca de tamaño normal. Linfonodos mediastinicos de tamaño normal. Linfonodos retrocrurales levemente aumentados de tamaño, de hasta 8 mm en el eje menor. No se observan lesiones traumáticas ni infiltrativas en esqueleto torácico
IMPRESIÓN DIAGNÓSTICA: Nódulos pulmonares bilaterales compatibles con metástasis. Ganglios retrocrurales levemente aumentados de tamaño